Tomografía computada de tórax

Antecedentes clínicos:
Post operada reconstruccion esofago-gastrico. Consulta por odinofagia. Obs mediastinitis. se compara con tomografía del 30-03-2017.

Hallazgos:
Se observa una sonda nasoyeyunal que se extiende desde la región del esófago cervical hasta el duodeno. Estómago ascendido a través del mediastino anterior, con anastomosis esófago - gástrico proximal a nivel de la región esternoclavicular izquierda. Los cambios descritos en relación a la anastomosis, al plano cutáneo en la región cervical izquierda y hacia el plano profundo del mediastino superior prevascular de aspecto inflamatorio que se identifican de menor magnitud, Persistiendo el trayecto fistuloso , actualmente más definido, hasta la piel en la región supraesternal. Las colecciones cervical baja izquierda y del mediastino superior en la región esternoclavicular derecha, descritas en estudio previo, actualmente no se definen claramente, sólo se observa leve aumento de atenuación del tejido adiposo, sin una clara colección. Hacia inferior los cambios inflamatorios no sobrepasan la región del manubrio esternal en el mediastino. No se observan signos de osteólisis. Articulaciones externo claviculares de morfología conservada. Glándula tiroides estructura de morfología conservada. Retornos venosos sistémicos normales. Leve disminución de calibre de la vena braquiocefálica derecha, sin cambios. Troncos supraaórticos permeables de calibre conservado. No se identifica linfonodos mediastínicos aumentados de tamaño Corazón de tamaño normal. Tráquea y bronquios principales permeables. No se observa focos de condensación ni nódulos pulmonares sospechosos. Bandas atelectásicas basales posteriores bilaterales.

Impresión:
Los cambios de aspecto inflamatorios cervicales inferiores y del mediastino superior, así como las colecciones descritas en el estudio previo, actualmente de menor magnitud, persistiendo el trayecto fistuloso hacia la piel actualmente más definido.